TC de tórax
Descripción de hallazgos: Se logra adecuado contraste a nivel de arteria pulmonar y sus ramas segmentarias. No se observan defectos de llene sugerentes de trombos. Arteria pulmonar a nivel de la bifurcación mide 34 mm. Leve aumento del tamaño del ventrículo derecho, mide 55 mm. No se observa desviación del septo. Relación VD/VI mayor a 1. Árbol tráqueo-bronquial principal permeable. Grandes vasos mediastínicos de trayecto y calibre normal. Pulmones bien insuflados, sin imágenes de condensación. Opacidades en vidrio esmerilado distribuidas en el segmento apical del LSD, segmento lateral del lóbulo medio y segmento basal posterior derecho, de carácter inespecífico. Pequeñas bandas de aspecto atelectásico subsegmentarias en la língula. Leve derrame pleural derecho. Linfonodos mediastínicos de tamaño normal. Fracturas parciales por aplastamiento de vértebras T10 a T12
Impresión: Examen negativo para tromboembolismo pulmonar. Cardiomegalia. Signos de hipertensión pulmonar. Fracturas por aplastamiento.